TC de tórax

Hallazgos:
Aorta torácica ascendente levemente aumentada de calibre, mide 41 mm. Aorta torácica descendente mide hasta 30 mm. Mínima ateromatosis cálcica en el arco aórtico. No se identifican imágenes sugerentes de disección. Calcificaciones de la válvula aórtica. Tronco de la arteria pulmonar aumentado de calibre de 33 mm de diámetro. Corazón de tamaño aumentado a expensas de las cámaras cardíacas izquierdas. Linfonodos mediastínicos de tamaño normal. Superficies pleurales y pericardio sin alteraciones. Árbol traqueo-bronquial principal permeable. Se identifican focos de condensación. Nódulo pulmonar de 8 mm en el segmento lateral del lóbulo medio (imagen 150). En el segmento basal lateral del lóbulo inferior derecho se observan otros dos pequeños nódulos de hasta 4 mm (imagen 181 y 197). Otros pequeños nódulos de 3 mm el LII (imagen 174 y 191) Esqueleto torácico sin lesiones.

Impresión:
Dilatación aneurismática de la aorta torácica. Cardiomegalia. Aumento del calibre del tronco de la arteria pulmonar, lo que puede estar en contexto de hipertensión pulmonar. Nódulos pulmonares bilaterales de naturaleza indeterminada. Mínima ateromatosis aórtica. Calcificaciones de válvula aórtica.